TOMOGRAFÍA COMPUTADA DE TÓRAX

HALLAZGOS:
Tráquea y bronquios principales permeables. Disminución de volumen del pulmón derecho de hiperinsuflación compensatoria del pulmón derecho. Cambios postquirúrgicos visibles en el bronquio para el lóbulo superior derecho, posiblemente por segmentectomía apical y posterior. Distorsión de la arquitectura del pulmón derecho, con bronquiectasias cilíndricas en prácticamente la totalidad del segmento anterior del lóbulo superior. También se observan algunas bronquiectasias en segmentos basal lateral y superior. Vidrio esmerilado parcheado y pequeños focos de condensación periféricos en ambos lóbulos del pulmón izquierdo. Engrosamiento pleural de aspecto neoplásico adyacente al borde interno del aspecto lateral de la séptima costilla derecha, que determina osteolisis de ésta e impronta el pulmón, parcialmente calcificada, que mide aproximadamente de 52 x 31 mm en sus ejes transversos máximos, con una lesión satélite de menor tamaño hacia caudal y posterior. No se observa derrame pleural, ni neumotórax. Aorta y tronco de arteria pulmonar de calibre normal. Ateromatosis aórtica. Dilatación de la rama izquierda de la arteria pulmonar hasta 20 mm. Se observan múltiples defectos de llenado parcialmente oclusivos en la rama para segmento anterior y ramas subsegmentarias del segmento apicoposterior de lóbulo superior izquierdo y língula, así como de las ramas segmentarias para todos los segmentos del lóbulo inferior, compatibles con trombos agudos. Dilatación de arterias bronquiales derechas hasta 5 mm. Corazón de tamaño normal. Relación VD/VI < 1. Ateromatosis coronaria. No se observa derrame pericárdico. No se observan linfonodos mediastínicos aumentados de tamaño. Acuñamiento anterior de las vértebras sexta y séptima, sugerente de fractura antigua.

IMPRESIÓN:
Tromboembolismo pulmonar agudo de múltiples ramas segmentarias y subsegmentarias de ambos lóbulos izquierdos, sin signos de sobrecarga derecha. Dilatación de la rama izquierda de la arteria pulmonar. Dilatación de arterias bronquiales derechas. Vidrio esmerilado y focos de condensación periféricos del pulmón izquierdo . Patrón indeterminado covid 19. Engrosamiento pleural neoplásico a nivel de la séptima costilla derecha. Acuñamiento anterior de las vértebras sexta y séptima, sugerente de fractura antigua. Ateromatosis aortocoronaria.